HALLAZGOS: Árbol traqueo-bronquial principal permeable. Nódulo de 5 mm en el segmento apical del LSD. Pequeño nódulo calcificado de 3 mm en el LSD, benigno. Tenues densidades nodulares centrolobulillares periféricas en la región apical del pulmón derecho. Fenómenos atelectásicos bibasales. Condensación periférica en el lóbulo inferior derecho, de base pleural. No se observa derrame pleural. Numerosos defectos de llene centrales en ramas arteriales pulmonares lobares, segmentarias y subsegmentarias bilaterales, compatibles con trombos, en este estudio no angiográfico. Dilatación de la aorta ascendente, mide 42.5 mm de diámetro. El resto de los segmentos aórticos y grandes vasos mediastínicos son de calibre conservado. El tronco de la arteria pulmonar mide 29 mm de diámetro. Placas de ateroma aórticas mixtas. Cámaras cardiacas de tamaño conservado, con relación VD/VI < 1. Leve cantidad de líquido pericárdico. Calcificaciones en plano valvular aórtico. No se observan linfonodos mediastínicos aumentados de tamaño. Nódulos tiroideos bilaterales, el mayor de 8 mm en el lóbulo tiroídeo izquierdo. Esqueleto torácico sin lesiones óseas destructivas.
IMPRESIÓN DIAGNÓSTICA: Tromboembolismo pulmonar bilateral, sin signos de sobrecarga ventricular derecha. Foco de condensación del LID sugerente de infarto pulmonar. Pequeño nódulo pulmonar derecho, de naturaleza indeterminada. Dilatación de la aorta ascendente. Ateromatosis mixta de la aorta. Bocio nodular.